HALLAZGOS: Vía aérea principal permeable. Atelectasias pasivas casi completas de ambos lóbulos inferiores y parciales de los aspectos posteriores de ambos lóbulos superiores, sin cambios. Vidrio esmerilado en las porciones declives de ambos pulmones, asociado a tenue engrosamiento septal liso en los ápices pulmonares, similar a estudio previo. Pequeños granulomas calcificados de hasta 3 mm (imágenes 290 y 57) en el lóbulo medio y segmento basal posterior del LID, benignos. No se observan nódulos pulmonares sospechosos en parénquima evaluable. Derrame pleural bilateral moderado, de similar cuantía que en estudio previo. Elongación de vasos supraaórticos. Dilatación de la aorta ascendente y descendente torácica, sin cambios. Tronco de la arteria pulmonar de 33 mm. Ateromatosis calcificada de vasos supraaórticos y aorta. Cardiomegalia global, no se observa derrame pericárdico. Marcapasos bicameral en región torácica izquierda con extremos distales de electrodos en aurícula y ventrículos derechos. Ateromatosis coronaria. Linfonodos mediastínicos de tamaño normal. Múltiples lesiones óseas, osteolíticas y osteoblásticas, que comprometen cuerpos vertebrales cervicales y torácicos, esternón, arcos costales bilaterales y clavícula derecha. Múltiples lesiones hipodensas redondeadas en ambos lóbulos hepáticos y severa hidronefrosis izquierda con atrofia renal, sin cambios.
IMPRESIÓN: Signos de edema pulmonar asociado a derrame pleural bilateral moderado, de similar cuantía respecto a estudio previo. Determina atelectasia pasiva casi completa de ambos lóbulos inferiores, sin cambios. Cardiomegalia, dilatación aórtica y del tronco de la arteria pulmonar, de similar magnitud. Múltiples lesiones de aspecto metastásico en el esqueleto torácico visible, estables. Resto sin variaciones significativas.